Descripción de hallazgos: Traquea y vía aérea central permeables. Pulmones adecuadamente insuflados, sin imágenes de condensación ni nódulos sospechosos. No observo derrame pleural o derrame pericárdico. Corazón, estructuras vasculares mediastínicas de calibre y trayecto normal. No observo lesiones óseas sospechosas.
Impresión diagnóstica: Sin evidencia de diseminación neoplásica torácica.